INFORME DE TC DE TÓRAX
HALLAZGOS: En el territorio vascular pulmonar se observan defectos de llene para arterias en el lóbulo superior, lóbulo medio y lóbulo inferior derecho, compatibles con tromboembolismo pulmonar. El tronco de la arteria pulmonar es de calibre normal y la relación VD-VI es menor de 1. En el parénquima pulmonar no se observan focos de condensación. En el segmento posterior del lóbulo inferior derecho visualizo una opacidad nodular de 2 cm que se asocia a una banda atelectásica y que se sugiere controlar dado que puede estar relacionado con el tromboembolismo. No se visualizan otras formaciones nodulares en el parénquima. Marcado engrosamiento del plano cutáneo en la mama derecha.
IMPRESIÓN: Hallazgos compatibles con tromboembolismo pulmonar, sin signos de sobrecarga ventricular derecha. Nódulo de base pleural que se sugiere controlar.